INFORME DE TC DE TÓRAX
ANTECEDENTES: Control postquirúrgico. Hernia gigante.
DESCRIPCIÓN DE HALLAZGOS: Tráquea y bronquios permeables. Leve derrame pleural bilateral mayor derecha. Atelectasia en el lóbulo inferior derecho que compromete principalmente los segmentos basales y regiones posteriores. Leve atelectasia pasiva basal izquierda. No se observan nódulos sospechosos. Aorta torácica y arteria pulmonar de calibre conservado. Placas de ateroma en la pared aórtica. Corazón de tamaño normal. Leve cantidad líquido parte pericárdico. No se observan adenopatías hiliares o mediastínicas. Vía venosa con extremo en vena cava superior. Trombos pericatéter de la vena yugular derecha parcialmente oclusivo. Estructura ósea sin lesiones destructivas o infiltrativas
IMPRESIÓN: Leve derrame pleural bilateral. Atelectasia basal bilateral mayor a derecha. Trombo pericatéter de la vena yugular derecha